INFORME DE TC DE TÓRAX
HALLAZGOS: Se obtuvo buena representación del tronco y las ramas de la arteria pulmonar. No se observan defectos de llenado sugerentes de trombos. Calibre del tronco de la arteria pulmonar alcanza 2,4 cm. La relación entre el diámetro del ventrículo derecho y el ventrículo izquierdo es menor a 1. Engrosamiento septal y del intersticio peribroncovascular axial y periférico bilateral. Banda atelectásica de aspecto cicatricial en LSD. Condensaciones en ambos segmentos apicales de lóbulos superiores. Opacidad difusa en vidrio esmerilado en forma bilateral. Aumento de tamaño de las cámaras cardiacas, principalmente del ventrículo izquierdo. Moderado derrame pleural y cisural bilateral. Calcificaciones parietales del arco áortico.
IMPRESIÓN DIAGNÓSTICA: Examen negativo para TEP. Los hallazgos descritos son compatibles con edema pulmonar agudo. /addendum 11/10/2011 Addendum escrito por: Addendum: En relacion a la orejuela auricular izquierda se observa en fase arterrial contenido hipodenso que puede corresponder a trombo.